Tomografía computada de tórax
Descripción de hallazgos: Árbol traqueo-bronquial principal permeable. Impactaciones mucosas en la vía aérea distal del lóbulo superior derecho. No se observa imágenes de condensación ni nódulos mayores de 4 mm. Derrame pleural bilateral leve y atelectasias bibasales. Pericardio sin alteraciones. Corazón de tamaño normal. Grandes vasos mediastínicos de trayecto y calibre normales. Tronco de la arteria pulmonar mide 29 mm. No se observa linfonodos mediastínicos aumentados de tamaño. Alteración difusa de la densidad del esqueleto torácico, con tenues imágenes osteolíticas redondeadas y masa de partes blandas paravertebral derecha mal delimitada, ubicada en el nivel de D8, que se extiende al canal raquídeo a través del neuroforamen se asocia a compromiso osteolítico de la vértebra adyacente. Secuela de fractura del manubrio esternal. Lesión osteolítica en el octavo arco costal anterior izquierdo. Tiroides con parénquima heterogéneo. Sonda enteral avanzada al estómago. Pequeña hernia hiatal por deslizamiento. Imágenes hipodensas hepáticas de hasta 10 mm. Marcador metálico en región pectoral izquierda.
Impresión diagnóstica: Alteración difusa del esqueleto torácico, con lesión osteolítica costal izquierda y secuelas de fractura en esternón, que impresionan en contexto de enfermedad de base. Masa de partes blandas paravertebral dorsal derecha, de aspecto neoplásico, que puede corresponder a plasmocitoma o a implantes secundarios. Derrame pleural bilateral leve. Pequeña hernia hiatal.